Hallazgos:
Examen con artefacto de movimiento lo que limita la visualización, en estas condiciones: Dudoso defecto de llene para ramas de los segmentos posteriores del lóbulo inferior derecho. No se observan otros defectos de llene en el árbol arterial pulmonar sugerentes de trombos. Tronco de la arteria pulmonar de 25 mm de diámetro. Cámaras cardiacas de tamaño conservado, con relación VD/VI < 1. Pericardio sin alteraciones. Grandes vasos mediastínicos de trayecto y calibre normales. No se observan linfonodos mediastínicos aumentados de tamaño. Derrame pleural derecho laminar. Árbol traqueo-bronquial principal permeable. Pulmones sin imágenes de condensación ni nódulos sospechosos. Atelectasia subsegmentaria derecha. Banda atelectásica basal izquierda. Esqueleto torácico sin lesiones.

Impresión diagnóstica:
Dudoso defecto de llene para ramas segmentarias del LID, que impresiona de origen artefactual. Derrame pleural derecho laminar. Atelectasias subsegmentarias bibasales.